DESCRIPCIÓN DE HALLAZGOS:
Se logra regular cantidad de contraste en la arteria pulmonar, las ramas lobares. Ramas segmentarias bilaterales presentan menor opacificación, alcanzando aproximadamente 120 UH a derecha y 150 a izquierda. En estas condiciones no se identifican evidentes defectos de llene sugerentes de trombos. Derrame pleural bilateral, mayor a derecha con atelectasias pasivas adyacentes. Resto del examen sin cambios significativos.

IMPRESIÓN:
Examen técnicamente limitado. En estas condiciones no se observan evidentes émbolos pulmonares. Focos de condensación de aspecto embólico. Derrame pleural bilateral.